Tomografía computada de tórax

Hallazgos:
Tráquea y vía aérea central permeables. No se observan focos de condensación ni nódulos sospechosos. Algunas áreas de atrapamiento aéreo bilaterales, mayores en lóbulos superiores. Persisten opacidades reticulares periféricas bilaterales de predominio basal y opacidades en vidrio esmerilado bilaterales de distribución en parche, sin cambios. No se observa panalización. Enfisema paraseptal bilateral. No se observa derrame pleural. Linfonodos paratraqueales inferiores derechos y subcarinales de hasta 8 mm. Leve aumento de calibre del tronco de la arteria pulmonar hasta 31 mm. Corazón aumentado de tamaño. Placas ateromatosas calcificadas aorto coronarias. Signos de revascularización miocárdica. Marcapaso pectoral izquierdo con electrodo con extremo en ventrículo derecho. Calcificaciones pericárdicas o miocárdicas en relación a pared lateral del ventrículo izquierdo, sin cambios. Mínimo neumoperitoneo y mínima cantidad de líquido libre peritoneal. Alambres de esternotomía continuos.

Impresión:
Signos de enfisema asociado a fibrosis pulmonar, sin variaciones significativas respecto a mayo de 2014. Opacidades en vidrio esmerilado bilaterales sin cambios. Algunos signos de enfermedad de la vía aérea. Cardiomegalia y ateromatosis aorto coronaria.